TOMOGRAFÍA COMPUTADA DE TÓRAX
HALLAZGOS: Árbol tráqueo-bronquial principal permeable. Grandes vasos mediastínicos de trayecto y calibre normal. Persisten múltiples focos parcheados con atenuación en vidrio esmerilado, de predominio basal y periférico, de menor tamaño y mayor densidad con respecto a estudio previo, no hay nuevos focos ni areas cavitadas. Nódulo sólido de 4 mm en el segmento lateral del lóbulo inferior derecho, sin cambios. No se observa derrame pleural. No se observa linfonodos mediastínicos aumentados de tamaño. Corazón de tamaño normal.
IMPRESIÓN DIAGNÓSTICA: Neumopatia multifocal, que muestra disminucion de tamaño y mayor grado de organizacion de las lesiones parenquimatosas, evolucion sugerente de neumonia organizada.